Tomografía computada de tórax

Hallazgos:
Examen con artefacto de movimiento respiratorio. Árbol traqueo-bronquial principal permeable. Pulmones hipoinsuflados, con foco de relleno alveolar central en el segmento posterior del lóbulo superior derecho. Bandas atelectásicas subsegmentarias bibasales mayores a izquierdas. No se observan focos de condensación ni nódulos sospechosos. No se observa neumotórax, derrame pleural ni pericárdico. Corazón de tamaño levemente aumentado. Cayado aórtico con algunas calcificaciones en su pared. Tronco de la arteria pulmonar mide 31 mm de diámetro. Grandes vasos mediastínicos de trayecto y calibre normales. No se observan linfonodos mediastínicos aumentados de tamaño. Columna dorsal con cambios degenerativos multisegmentarios. Posible rasgo de fractura en el arco posterior de la décima costilla derecha. Fracturas antiguas, consolidadas, de la quinta a la octava costilla derecha.

Impresión diagnóstica:
Foco de relleno alveolar en lóbulo superior derecho podría corresponder a foco contusión sin poder descarta de la etiología inflamatoria infecciosa. Cardiomegalia. Dilatación del tronco de la arteria pulmonar. Posible rasgo de fractura del arco posterior de la décima costilla derecha, de aspecto agudo Espondilosis dorsal multisegmentaria. Fracturas antiguas consolidadas de quinta la octava costilla derechas.